TOMOGRAFÍA COMPUTADA DE TÓRAX

ANTECEDENTES:
Lesión cerebral y baja de peso.

HALLAZGOS:
Tráquea y bronquios permeables. No se observan focos de condensación. Granulomas calcificados bilaterales. No se observa derrame pleural. Aorta torácica y arteria pulmonar de calibre conservado. Corazón de tamaño normal. No se observan adenopatías hiliares o mediastínicas. Linfonodos cervicales inferiores y axilares normales. Estructura ósea sin lesiones destructivas o infiltrativas.

IMPRESIÓN:
Examen sin hallazgos sugerentes de enfermedad neoplásica en el tórax.